TC de tórax
Descripción de hallazgos: Árbol traqueo-bronquial principal permeable. Leve engrosamiento de la pared de bronquios lobares y segmentarios. Pulmones parcialmente insuflados, sin imágenes de condensación ni nódulos. Se observan áreas de menor atenuación en ambos campos pulmonares más acentuado en el lóbulo inferior izquierdo. Superficies pleurales y pericardio sin alteraciones. Corazón con prominencia de las cavidades derechas. Grandes vasos mediastínicos de trayecto y calibre normales. El tronco de la arteria pulmonar mide 22 mm, la aorta ascendente mide 31 mm y la aorta descendente 22 mm. Linfonodos mediastínicos superiores aumentados de tamaño de hasta 20 mm. Esqueleto torácico sin lesiones. Esófago moderadamente distendido, con gas en su interior, sin evidente engrosamiento parietales. Hernia de Morgagni, sin signos de complicación. Ganglios cervicales inferiores aumentados de tamaño. Vértebra dorsal en mariposa. Suturas metálicas esternales.
Impresión: Adenopatías mediastínicas y cervicales inferiores. Areas de menor densidad en el parénquima que sugieren cambios obstructivos de la vía aérea, de aspecto secuelar. Dilatación del esófago torácico.